Tomografía computada de tórax

Descripción de hallazgos:
Disminución de volumen del lóbulo superior derecho con dilatación bronquial y aglutinación de estructuras bronco-vasculares. En la región apical se observa un foco de ocupación del espacio aéreo que mide 34 x 17 mm., con aspecto de un foco cicatricial. Leve desviación del mediastino superior a derecha. No se observan focos de consolidación pulmonar ni nódulos. Superficies pleurales normales. Grandes vasos de configuración normal. Ateromatosis aórtica. La aorta ascendente mide 33 mm. y la descendente 31 mm. El tronco de la arteria pulmonar principal mide 32 mm. Corazón de tamaño normal. Linfonodos hiliares y mediastínicos sin alteración.

Impresión:
§ Disminución de volumen y bronquiectasias en el lóbulo superior derecho con un foco de ocupación del espacio aéreo en este mismo nivel que posiblemente corresponde a una cicatriz. Dichas alteraciones son compatibles con secuelas de tuberculosis. Con este examen no es posible descartar actividad. § Aumento de calibre de la arteria pulmonar principal. § Ateromatosis aórtica.